Tomografía computada de tórax

Descripción de hallazgos:
Aorta torácica permeable, de trayecto y calibre normales en sus segmentos torácicos. Medidas de la aorta torácica: Segmento Medida (mm) Anillo valvular aórtico 23 x 21 Porción sinusal 27 x 27 x 26 Unión sino-tubular 23 x 24 Aorta ascendente proximal 23 x 22 Aorta ascendente distal 23 x 22 Arco aórtico distal 18 x 19 Istmo 18 x 17 Aorta descendente 16 x 16 Troncos supraaórticos permeables y de calibre conservado. En comparación con examen previo se observa disminución significativa del engrosamiento parietal difuso de la arteria innominada y de ambas arterias subclavias, persistiendo un mínimo engrosamiento en arterias carótidas comunes asociado a leves cambios inflamatorios del tejido adiposo perivascular. Normal nacimiento de arterias coronarias a partir de sus respectivos senos coronarios, Leve estenosis de las arterias subclavias derecha e izquierda distal y axilar izquierdas, menor que en el examen previo. Tronco de la arteria pulmonar de calibre normal, mide 25mm, sin alteraciones parietales. Corazón de tamaño normal. No se observa derrame pleural. Pericardio sin alteraciones. No se observan linfonodos mediastínicos aumentados de tamaño. Árbol tráqueo-bronquial principal permeable. No se observa focos de condensación ni nódulos de aspecto sospechoso. Esqueleto torácico sin lesiones traumáticas ni infiltrativas evidentes.

Impresión:
Control de enfermedad Takayasu, con disminución de los cambios inflamatorios de los troncos supraaórticos. Leve estenosis subclavia y axilar bilateral